TC de tórax

Hallazgos:
Árbol traqueo-bronquial principal permeable. Engrosamiento de las paredes bronquiales. No se observa foco de condensación. Pequeño nódulo pulmonar sólido de 2 mm ubicado en el segmento anterior del LSD (imagen 60) y otro nódulo en vidrio esmerilado de 5 mm en el segmento basal lateral del LID (imagen 179) sin significado patológico específico. No se observa nódulos de morfología sospechosa. Superficies pleurales y pericardio sin alteraciones. Corazón de tamaño normal. Calcificaciones en arterias coronarias. Dilatación de aorta ascendente, mide hasta 40 mm. Placas calcificadas aórticas y de vasos supraaórticos, no significativas. No se observa adenopatías mediastínicas, hiliares ni axilares. Esqueleto torácico sin lesiones traumáticas ni infiltrativas evidentes. Aumento de la cifosis dorsal e incurvación escoliótica de convexidad derecha. Espondilosis dorsal multisegmentaria. Quistes renales bilaterales.

Impresión:
Leve dilatación de aorta ascendente. Ateromatosis aórtica y coronaria